HALLAZGOS:
Examen técnicamente adecuado, con buena opacificación de la arteria pulmonar y sus ramas. No se observan defectos de llene en el árbol arterial pulmonar compatibles con trombos. Tronco de la arteria pulmonar de 34 mm de diámetro. Cámaras cardiacas de tamaño conservado, con relación VD/VI menor a 1. Resto de los grandes vasos mediastínicos de calibre normal. Adenopatía paratraqueal inferior derecha de hasta 10 mm. No se observa derrame pleural ni pericárdico. Árbol traqueo-bronquial principal permeable. Extensas opacidades pulmonares en vidrio esmerilado, que comprometen todo los lóbulos pulmonares, predominantemente peribroncovasculares, perihiliares, asociado a engrosamiento septal con apariencia de empedrado y con algunos focos condensantes en lóbulos inferiores. Impresiona el comrpromiso mayor al 70% del parénquima pulmonar. En el esqueleto torácico no se observan lesiones óseas destructivas.

IMPRESIÓN:
Examen sin evidencias de tromboembolismo pulmonar. Extensa neumopatía multifocal inespecífica para COVID-19, se debe incluir este y otros diagnósticos diferenciales. Dilatación del tronco de la arteria pulmonar. Adenopatías mediastínicas.